Hallazgos:
Tráquea y bronquios permeables, de calibre conservado. Leve ascenso del hemidiafragma derecho. Enfisema pulmonar de predominio centrolobulillar, mayor en lóbulos superiores. Opacidades reticulares de predominio periférico, que pueden corresponder a una enfermedad intersticial, sin cambios al comparar con estudio del año 2012. Pequeños nódulos pulmonares sin cambios respecto a estudio previo. No se observa derrame pleural. Grandes vasos mediastínicos de trayecto y calibre conservados. Arteriosclerosis aórtica, de troncos supraaórticos y de arterias coronarias. Gruesas calcificaciones en el anillo de la válvula aórtica. Corazón aumentado de tamaño. Plastía valvular mitral. Hipertrofia ventricular izquierda. Cambios post cirugía de revascularización miocárdica. Linfonodos hiliares y mediastínicos de tamaño normal. Suturas metálicas esternales.

Impresión diagnóstica:
Enfisema pulmonar. Pequeños nódulos pulmonares de naturaleza indeterminada, sin cambios al comparar con estudio anterior. Valvulopatía aórtica. Cardiomegalia e hipertrofia del VI. Arterioesclerosis aórtica y coronaria.